Informe de TC de tórax
Descripción de hallazgos: Vía aérea principal permeable. Secreciones en la tráquea y bronquio fuente derecho. Engrosamiento difuso de las paredes bronquiales. No se observa focos de condensación. Leve enfisema paraseptal y moderado centrolobulillar. Opacidades reticulares pulmonares bilaterales periféricas, asociadas a vidrio esmerilado y bronquiolectasias por tracción, con leve predominio superior, con un foco de panalización en el segmento anterior del lóbulo superior derecho. Nódulo pulmonar sólido densamente calcificado en el centro, de 15 mm, ubicado en el segmento basal anterior del lóbulo inferior izquierdo en contacto con la superficie pleural, benigno. No se observa nódulos de morfología sospechosa. No se identifica derrame pleural. Grandes vasos mediastínicos de calibre normal. Corazón de tamaño normal. Calcificaciones en los velos de la válvula aórtica y en arterias coronarias. No se observa derrame pericárdico. Linfonodos mediastínicos de tamaño normal. Sin lesiones óseas de carácter destructivo.
Impresión: Enfisema y enfermedad pulmonar difusa fibrosante, en relación con hábito tabáquico. Ateromatosis coronaria.